Hallazgos:
Ca de recto. Hallazgos Se cuenta con examen previo de septiembre 2010 para comparar. Tráquea y bronquios fuentes de calibre normal, permeables. No se identifican linfonodos mediastínicos, hiliares ni axilares aumentados de tamaño. Corazón de tamaño normal. Como variante anatómica, se observa un doble arco aórtico. Volúmenes pulmonares copnservados. No han aparecido nódulos pulmonares. No hay derrame pleural. Tampoco se evidencian lesiones óseas.

Impresión:
Examen sin evidencias de diseminación intratorácica de neoplasia primaria conocida.